Hallazgos: Árbol traqueo bronquial principal permeable. No se identifica focos de condensación ni nódulos mayores de 4 mm. Superficies pleurales y pericardio sin alteraciones. Corazón de tamaño normal. Grandes vasos mediastínicos de calibre y trayectos habituales. No se identifica linfonodos aumentados de tamaño. No se identifica lesiones óseas infiltrativas.
Impresión: Examen sin evidencias de diseminación de primario conocido.